Hallazgos: Examen técnicamente adecuado, con buena opacificación de la arteria pulmonar y sus ramas. No se observan defectos de llene en el árbol arterial pulmonar compatibles con trombos. Tronco de la arteria pulmonar de 20 mm de diámetro. Cámaras cardiacas de tamaño conservado, con relación VD/VI < 1. Grandes vasos mediastínicos sin alteraciones. No se observan linfonodos mediastínicos aumentados de tamaño. Moderado derrame pleural a izquierda y loculado a derecha y pericardio sin alteraciones. Árbol traqueo-bronquial principal permeable. Atelectasia pasiva a izquierda y de segmentos basales posterior y lateral a derecha. Focos parcheados de vidrio esmerilado de predominio periférico a derecha. No se identifican focos categóricos de condensación. Esqueleto torácico sin lesiones. Incidentalmente se identifican signos de daño hepático crónico asociado a ascitis perihepatica y periesplenica.
Impresión: Examen sin evidencias de tromboembolismo pulmonar. Derrame pleural loculado a derecha y moderado a izquierda asociado a atelectasias pasivas adyacentes. Focos parcheados periféricos derechos de vidrio esmerilado, que pueden estar en e contexto de etiología inflamatorio-infeccioso.